TC de tórax

Descripción de hallazgos:
Catéteres venosos centrales subclavio derecho y yugular izquierdo, con su extremo distal en la aurícula derecha y vena cava superior respectivamente. Trombo parcialmente oclusivo en vena yugular derecha,de menor tamaño. Tubo traqueal bien situado. Traquea y bronquios principales permeables. Sonda enteral con su extremo distal en situación infradiafragmatica. Electrodos epipercardicos, sin cambios. Disminución de las opacidades en vidrio esmerilado bilaterales visibles previamente. Atelectasia de los segmentos basales del LII. Catéter de drenaje pleural izquierdo. Derrame laminar izquierdo. Leve derrame pleural derecho y atelectasia pasiva del parénquima adyacente. No se observan nódulos mayores de 4 mm, en estas condiciones. Restantes vasos mediastínicos sin cambios. Corazón sin cambios. No se observan linfonodos mediastínicos aumentado de tamaño. Cambios post quirúrgicos con esternotomía media con suturas metálicas continuas.

Impresión diagnóstica:
Persiste leve derrame pleural derecho y laminar a izquierda. Disminuciones de las opacidades parcheadas en vidrio esmerilado pulmonares bilaterales, inespecíficas. Resto del estudio sin cambios.